TOMOGRAFÍA COMPUTADA DE TÓRAX
HALLAZGOS: Arteria pulmonar adecuadamente contrastada, se observa leve dilatación del tronco de la arteria pulmonar que mide hasta 3 cm. No se observan defectos de llene sugerentes de tromboembolismo pulmonar. Corazón aumentado de tamaño. Calcificaciones en los trayectos de arterias coronarias. Ateromatosis cálcica de arco aórtico y aorta descendente, la que se observa dilatada hasta 3,8 cm. Tráquea y bronquios principales permeables. No se observan adenopatías mediastínicas. No se observan focos de condensación ni derrame pleural.
IMPRESIÓN: Signos sugerentes de hipertensión pulmonar. Examen negativo para tromboembolismo pulmonar. Cardiomegalia. Ateromatosis cálcica aórtica y de arterias coronarias.